Hallazgos:
Los nódulos pulmonares de 5 y 7 mm. ubicados en el lóbulo inferior izquierdo no presentan cambios al comparar con estudios anteriores. El pequeño nódulo subpleural en la cisura mayor izquierda tampoco presenta cambios significativos, mide 2-3 mm. Se observa aparición de otros nódulos. Enfisema pulmonar. Superficies pleurales normales. Grandes vasos de configuración y calibre conservado. No se observan linfonodos hiliares o mediastínicos aumentados de tamaño.

Impresión:
Nódulos pulmonares izquierdos sin cambios al comparar con estudios anteriores.